DESCRIPCIÓN DE HALLAZGOS: Examen técnicamente adecuado, con buena opacificación de la arteria pulmonar y sus ramas. No se observan defectos de llene endovasculares en el árbol arterial pulmonar compatibles con trombos. Tronco de la arteria pulmonar de 25mm de diámetro. Relación VD/VI < 1. Ambos valores en rango normal. Grandes vasos mediastínicos sin alteraciones. Linfonodos mediastínicos de tamaño normal. Corazón de tamaño normal. Se observa una masa pleural, con densidad de partes blandas, 29 x 19 x 25mm, de bordes bien definidos, con realce heterogéneo y un centro necrótico. No se observa derrame pericárdico. Árbol traqueo-bronquial principal permeable. Pulmones escasamente insuflados. Presenta un foco de condensación basal izquierdo asociado a atelectasia y otro pequeño foco en la língula. Bandas atelectásicas en los segmentos del lóbulo inferior derecho. Nódulo tiroideo izquierdo de 6mm. No se observa derrame pleural. Esqueleto torácico sin lesiones. Se observan al menos dos cálculos calcificados en la vesícula biliar, de hasta 26mm.
IMPRESIÓN DIAGNÓSTICA: Examen sin evidencias de tromboembolismo pulmonar. Condensación basal izquierda, asociada a atelectasia; y otro pequeño foco de condensación lingular. Masa pleural izquierda, de aspecto no agresivo, sugerente de un tumor fibroso pleural. Se sugiere estudio histológico. Nódulo tiroideo izquierdo. Colelitiasis.